Tomografía computada de tórax
Hallazgos: Tráquea y bronquios principales de calibre normal, permeables. Tapones mucosos aislados en bronquios subsegmentarios del lóbulo medio y lóbulo superior derecho. Nódulos pulmonares bilaterales sólidos, de hasta 5 mm, que no han variado respecto del control tomográfico previo. Persiste leve enfisema paraseptal y centrolobulillar. Bulla subpleural adyacente a cisura mayor y quistes pulmonares asociado, sin cambios. No se han agregado nuevas lesiones nodulares pulmonares ni áreas de condensación. Banda atelectásica en lóbulo inferior izquierdo asociado a bronquiectasias y bronquiolectasias cilíndricas. No se ha agregado derrame pleural. Corazón de tamaño y configuración normales. Ateromatosis aortocoronaria, con placas de ateroma mixtas. Vena cava superior permeable. Catéter venoso subclavio izquierdo con extremo distal en vena braquiocefálica ipsilateral. Disminución de calibre del tronco venoso braquiocefálico izquierdo. Arteria pulmonar de calibre normal. Leve dilatación de arterias bronquiales, sin cambios. No s e han agregado adenopatías en mediastino ni axilares. Hernia del hiato por deslizamiento sin cambios. Pared del tórax sin lesiones. No se identifica un nuevas lesiones óseas. Persisten cambios degenerativos de la columna dorsal.
Impresión diagnóstica: Control Ca de colon. Nódulos pulmonares bilaterales sólidos estables. Leve enfisema pulmonar bilateral y tapones mucosos subsegmentarios, sin cambios. Atelectasia subsegmentaria en lóbulo inferior izquierdo asociado a algunas bronquiectasias. Resto sin variación.